TC DE TÓRAX
DESCRIPCIÓN DE HALLAZGOS: Tráquea y bronquios principales permeables. Pulmones adecuadamente insuflados, presentan extenso engrosamiento difuso de los septos interlobulillares, liso, que respeta a lóbulo inferior izquierdo. Opacidad de relleno alveolar que compromete el segmento superior del lóbulo inferior derecho. Pequeños focos de consolidación en los segmentos basales del lóbulo inferior derecho. Múltiples nódulos pulmonares bien delimitados, a modo de ejemplo un nódulo de 8 mm en lóbulo superior derecho (imagen 66) nódulo de 6 mm en lóbulo inferior izquierdo (imagen 149) nódulo de 5 mm en lóbulo superior derecho (imagen 75). Se ha drenado derrame pleural derecho y existe un drenaje multi propósito percutáneo en el seno costofrénico derecho. Derrame pleural izquierdo de leve cuantía. Numerosos linfonodos mediastínicos parcialmente calcificados. Aorta torácica con calcificación parietal moderada. No observo derrame pericárdico. Se observa lesiones óseas escleróticas en el cuerpo vertebral D5 y varios arcos costales.
IMPRESIÓN DIAGNÓSTICA: Disminución de gran derrame pleural derecho, con drenaje percutáneo in situ. Derrame pleural izquierdo leve. Alteración difusa del parénquima pulmonar, sospechosa de linfangitis carcinomatosa, múltiples nódulos pulmonares y lesiones óseas escleróticas que sugieren neoplasia diseminada. Opacidad de relleno alveolar que compromete segmento superior del lóbulo inferior derecho.